Tomografía computada de tórax
Descripción de hallazgos: Tráquea y bronquios permeables, de calibre conservado. Parénquima pulmonar sin focos de condensación ni nódulos. Signos de enfermedad intersticial caracterizado por opacidades lineales de predominio subpleural en los lóbulos inferiores, língula y lóbulo medio. No se observan focos de condensación. No se observa derrame pleural. Grandes vasos de trayecto y calibre conservado. Ateromatosis aórtica y de arterias coronarias. Corazón de tamaño normal. Pericardio sin alteraciones. Linfonodos hiliares y mediastínicos de tamaño normal. No se identifican lesiones óseas.
Impresión: Signos de enfermedad pulmonar intersticial inicial. Ateroesclerosis aórtica y de arterias coronarias.